Tomografía computada de tórax

Descripción de hallazgos:
Árbol traqueobronquial principal permeable. No se observan imágenes de condensación. Pequeña opacidad nodular superior izquierda de 5 mm, sin cambios en los controles. Pequeño granuloma calcificado en el segmento basal lateral del lóbulo inferior derecho. Trazas de enfisema centrilobulillar. Superficies pleurales y pericardio sin alteraciones. No se observa derrame pleural. Grandes vasos mediastínicos de calibre y trayecto normales. El tronco de la arteria pulmonar mide 29 mm. Placas ateromatosas calcificadas de la aorta y los vasos supraaórticos. Corazón de tamaño normal. No se observan linfonodos mediastínicos ni hiliares aumentadas de tamaño. Pequeña calcificación de 7 mm en el tejido adiposo epipericárdico izquierdo, sin cambios. No se observan lesiones traumáticas ni destructivas del esqueleto torácico. Cambios degenerativos de la columna dorsal. Pequeña hernia diafragmática derecha, con contenido adiposo. Reservorio de quimioterapia ubicado en la región pectoral derecha, con el extremo distal del catéter insinuado en la unión cavo atrial.

Impresión:
Sin hallazgos sugerentes de diseminación en el tórax. Ateromatosis aórtica y coronaria.